TC de tórax
Hallazgos: Vía aérea principal permeable. Tubo traqueal a 37 mm de la carina. Extenso compromiso pulmonar caracterizado por opacidades en vidrio esmerilado de distribución periférica, de bordes geográficos, que comprometen todos los lóbulos pulmonares, en algunas zonas se acompañan de engrosamiento septal, constituyendo un patrón "en empedrado" y focos de condensación hacia las bases. No se observa derrame pleural. Grandes vasos mediastínicos de calibre normal. Corazón de tamaño normal, sin derrame pericárdico. Sonda enteral avanzada a estómago. No se observaron adenopatías según criterio de tamaño. Catéter subclavio derecho con extremo distal en vena yugular interna derecha. Sin lesiones óseas de carácter agresivo. Lesiones focales hepáticas hipodensas de aspecto quístico.
Impresión diagnóstica: Compromiso pulmonar multifocal, concordante con diagnóstico de referencia.